Hallazgos:
Aorta torácica elongada, de calibre normal, mide aproximadamente 38 mm en su porción ascendente y 27 mm en la descendente. Se observan múltiples placas de ateroma parcialmente calcificadas. Persiste disección de aorta descendente, sin observarse cambios significativos en su extensión, con inicio del lumen falso por sobre el hiato diafragmático. No hay variaciones significativas en los tamaños de los lúmenes falso ni verdadero. Troncos supraaórticos permeables, de calibre normal y trayecto elongado. Calcificación de arterias coronarias. Corazón de tamaño conservado. No se observa derrame pericárdico. Tronco de la arteria pulmonar de calibre normal, mide 24 mm. Linfonodos mediastínicos de tamaño normal. Vía aérea central permeable. Tenues opacidades en vidrio esmerilado periféricas en língula y lóbulos inferiores, inespecíficas, sin variaciones. Persiste la opacidad plana de aspecto nodular de 7 mm en el plano cisural derecho y 3 nódulos pulmonares izquierdos de hasta 4 mm, sin cambios. Bronquiectasias cilíndricas del lóbulo medio, asociado a signos de atelectasia parcial. No se observa derrame pleural ni neumotórax.

Impresión diagnóstica:
Disección aórtica tipo B, con compromiso principalmente de aorta abdominal, sin cambios significativos en calibre ni extensión desde el año 2013. Resto del examen no muestra variaciones significativas.